TC de tórax

Hallazgos:
Árbol traqueo-bronquial principal permeable. Leve engrosamiento de bronquios principales y segmentarios. Atelectasias subsegmentarias lineales bilaterales. Pulmones adecuadamente insuflados. Múltiples focos parcheados, de predominio periféricos, en vidrio esmerilado, bilaterales asociado a focos de condensación bibasales subpleurales y otros pequeños focos de condensación en el resto del parénquima pulmonar. No se observan nódulos pulmonares sospechosos. Superficies pleurales y pericardio sin alteraciones. Mínimo derrame pleural bilateral. Corazón de tamaño normal. Grandes vasos mediastínicos de trayecto y calibre normales. No se observan linfonodos mediastínicos mayores de 10 mm de diámetro menor. Sin embargo se observan linfonodos periaórticos prominentes. Aumento de tamaño de linfonodos hiliares. Esqueleto torácico sin lesiones focales evidentes.

Impresión diagnóstica:
Compromiso parenquimatoso pulmonar bilateral que puede corresponder a etiología inflamatoria-infecciosa como primera posibilidad. Controlar. Atelectasias subsegmentarias bilaterales. Leve engrosamiento del intersticio axial central. Adenopatías hiliares bilaterales. Mínimo derrame pleural bilateral.